Tomografía computada de tórax

Descripción de hallazgos:
Válvula aórtica bicúspide tipo Sievers 0, con gruesa calcificación que limita parcialmente la movilidad. Origen de los vasos coronarios desde los dos distintos de senos, no identificando placas obstructivas proximales significativas. Dilatación de la raíz y la aorta torácica ascendente. Restantes segmento de la aorta torácica de calibre normal. No identifico flaps de disección, imágenes de hematomas intramurales ni calcificaciones parietales significativas aórticas. Las medidas aproximadas de la raíz y aorta torácica son: Anillo 36 x 25 mm, región sinusal 45 x 37 mm, unión seno tubular 34 mm, aorta torácica ascendente proximal de 39 mm, aorta ascendente distal 47 mm, arco aórtico 26 mm, aorta descendente 24 mm y a nivel del diafragma. 20 mm. Troncos vasculares supraaórticos de origen convencional y calibre normal, sin alteraciones parietales significativas. Corazón con signos de dilatación ventricular derecha e hipertrofia ventricular izquierda. La pared septal presenta un espesor de 16 mm y la pared posterior 13 mm. Válvula mitral de morfología conservada. Mínima cantidad de líquido derrame pericárdico. Superficies pleurales sin alteraciones. Tronco de la arteria pulmonar mide 21 mm. Vía aérea central principal permeable. No identifico focos de condensación ni nódulos sospechosos. No se aprecian adenopatías mediastínicas. Esqueleto torácico sin lesiones infiltrativas evidentes.

Impresión:
Aorta bicúspide. Leve anuloectasia de la raíz aórtica y dilatación de la aorta torácica ascendente. Cardiomegalia, con signos de hipertrofia ventricular izquierda y dilatación de la aurícula izquierda.